Informe de TC de tórax
Descripción de hallazgos: Árbol traqueo-bronquial principal permeable. No se observan focos de condensación. Ya no se observan las opacidades centrolobulillares en vidrio esmerilado en el segmento lateral del lóbulo medio. Persiste sin cambios el nódulo adosado a la pleura de 4 mm, en el segmento lateral del LM compatible con linfonodo y pequeño nódulo sólido subpleural de 2- 3 mm en el segmento posterior del lóbulo superior derecho (imagen 56). No se observa derrame pleural. Grandes vasos mediastínicos de trayecto y calibre normal. Placas de ateroma calcificadas aórticas y en arterias coronarias. No se observa linfonodos mediastínicos aumentados de tamaño. Corazón de tamaño normal. Reservorio de quimioterapia subcutáneo en región pectoral izquierda con catéter subclavio ipsilateral con extremo distal en tronco venoso. Este vaso no presenta lúmen visible lo que hace suponer una secuela de trombosis. Cambios degenerativos de columna dorsal. No se observan lesiones óseas de aspecto agresivo.
Impresión: Examen sin cambios al comparar con estudio previo.